HALLAZGOS:
Artefactos de movimiento, lo que limita la evaluación de los vasos en los lóbulos inferiores. Se obtiene adecuada opacificación del tronco de la arteria pulmonar, sus ramas principales, lobares, segmentarias y subsegmentarias, sin imágenes sugerentes de trombos. El tronco de la arteria pulmonar mide 27 mm. La aorta ascendente mide 34 mm y la aorta descendente, 27 mm. Aorta torácica y tronco supraaórticos permeables. Vía venosa subclavia derecha con extremo en vena cava superior. Corazón levemente aumentado de tamaño, con crecimiento de la orejuela izquierda. Relación VD/VI menor a 1. No hay derrame pericárdico. Algunas adenopatías paratraqueales bajas izquierdas de hasta 18 mm y numerosos linfonodos en el mediastino. No se observan adenopatías axilares. Lóbulo tiroideo derecho aumentado de tamaño, con captación heterogénea del contraste, impronta y desplaza la traquea hacia la izquierda a nivel de mediastino superior. Sonda naso gástrica. Árbol traqueo bronquial principal permeable y de calibre normal. Imágenes en vidrio esmerilado en el lóbulo superior derecho y segmento anterior del lóbulo superior izquierdo, lóbulo medio y algunos otros focos de relleno alveolar en lóbulo inferior derecho asociado a imágenes de “árbol en brote”. Leve derrame pleural bilateral. Los segmentos visibles de abdomen muestran quistes renales bilaterales.

IMPRESIÓN:
Examen negativo para TEP. Hallazgos compatibles con neumonia multifocal. Leve derrame pleural bilateral. Cardiomegalia. Bocio.